Informe de TC de tórax
Hallazgos: Traquea y bronquios principales permeables. Condensación de segmentos posteriores del LID. Moderado derrame pleural bilateral, mayor a derecha. Vasos mediastínicos de calibre conservado. Calcificaciones parietales aorticas. Crecimiento auricular izquierdo, con calcificaciones en el plano valvular mitral. Pericardio sin alteraciones. No se observan linfonodos mediastinicos, hiliares ni parietales aumentados de tamaño. Estructura osea sin hallazgos significativos.
Impresión: Moderado derrame pleural bilateral. Foco de condensacion en LID. Crecimiento auricular izquierdo con calcificaciones en el plano valvular mitral Ateromatosis aortica calcificada.